Descripción de hallazgos: Examen técnicamente limitado, con mayor contraste en la aorta que en la arteria pulmonar, pese a ello, se identifica un defecto de llene central en las ramas basales anterior y posterior derechas, compatibles con trombo agudo. Tronco de la arteria pulmonar de 28 mm de diámetro. Cámaras cardiacas de tamaño conservado, con relación VD/VI < 1. Moderado derrame pericárdico hiperdenso, sin cambios. Resto de grandes vasos mediastínicos sin alteraciones. Linfonodos paratraqueales y subcarinales prominentes, de hasta 10 mm de eje menor. Derrame pleural bilateral, de mayor cuantía que en examen previo, moderado a derecha y severo a izquierda. Árbol traqueo-bronquial principal permeable. Atelectasia subtotal del LII y parcial de los segmento lingulares y basales derechos, de mayor magnitud y extensión que tomografía previa. Nódulo subpleural apical derecho, sin cambios. Esqueleto torácico sin lesiones traumáticas ni infiltrativas evidentes. Pequeño nódulo tiroideo derecho de 9 mm de longitud. Vía biliar parcialmente visualizada, aumentada de calibre, sin factor obstructivo evidente.
Impresión: Tromboembolismo pulmonar agudo segmentario basal derecho, sin sobrecarga de cámaras cardiacas derechas. Moderado derrame pericárdico hiperdenso, sin cambios. Podría corresponder a contenido inflamatorio o hemático. Derrame pleural bilateral, severo a izquierda y moderado a derecha, con atelectasias secundarias, de mayor magnitud. Nódulo pulmonar derecho, de naturaleza indeterminada, sin cambios. Linfonodos mediastínicos prominentes. Pequeño nódulo tiroideo derecho.